TC DE TÓRAX

HALLAZGOS:
Tronco de arteria pulmonar de calibre normal. No observo defectos que sugieran tromboembolismo. Aorta torácica de calibre normal, con ateroma leve no complicado. Silueta cardíaca de tamaño global conservado. Engrosamiento y mínimo derrame del pericardio, sin calcificaciones. Leve derrame pleural bilateral discretamente mayor a izquierda. Linfonodos mediastínicos aumentados de tamaño de 10 mm en la región sub aórtica, paratraqueal, y en hilio pulmonar derecho. Tráquea y grandes bronquios permeables. Pulmones poco insuflados con atelectasias subsegmentarias en la base izquierda, no observo foco de condensación ni signos de enfermedad pulmonar intersticial.

IMPRESIÓN:
Examen negativo para tromboembolismo pulmonar. Signos de pericarditis. Leve derrame pleural bilateral. Adenopatías mediastínicas e hiliares, inespecíficas.